INFORME DE TC DE TÓRAX

HALLAZGOS:
Examen técnicamente adecuado, con buena opacificación de la arteria pulmonar y sus ramas. No se observan defectos de llene en el árbol arterial pulmonar compatibles con trombos. Tronco de la arteria pulmonar de 31 mm de diámetro. Corazón aumentado de tamaño, con ventrículo derecho balonado, con dilatación del ventrículo izquierdo. Grandes vasos mediastínicos sin alteraciones. Catéter subclavio derecho con su extremo distal en vena cava superior. Árbol traqueo-bronquial principal permeable. Multiples opacidads nodulares en vidrio esmerilado de distribución al azar, las de mayor tamaño son sólidas, marginadas por vidrio esmerilado en forma bilateral, con predominio en los segmentos pulmonares medios e inferiores. Leve engrosamiento septal. Atelectasias subsegmentarias basales izquierdas. Superficies pleurales y pericardio sin alteraciones. No se observan linfonodos mediastínicos aumentados de tamaño. Esqueleto torácico sin lesiones traumáticas ni infiltrativas evidentes.

IMPRESIÓN:
Examen sin evidencias de tromboembolismo pulmonar. Múltiples opacidades nodulares, algunas de ellas con halo en vidrio esmerilado, de probable origen inflamatorio-infeccioso. Signos de edema intersticial. Signos de cardiopatía dilatada.